INFORME DE TC DE TÓRAX
HALLAZGOS: Vía aérea principal permeable. Tubo traqueal con extremo distal insinuado en bronquio fuente derecho. Han aparecido múltiples focos de condensación de predominio peribroncovascular de distribución difusa. La lesión nodular cavitada conocida del segmento anterior del lóbulo superior izquierdo ha aumentado de tamaño, mide 24 mm en su eje mayor en el plano axial versus 34 mm en examen previo, presenta contenido hipodenso y burbujas de gas. Derrame pleural laminar bilateral. No se observa neumotórax. Grandes vasos mediastínicos permeables y de calibre conservado. Corazón de tamaño normal. Leve derrame pericárdico. No se observa adenopatías. Catéter yugular derecho con extremo distal insinuado en aurícula derecha. Sonda enteral avanzada a abdomen. Tiroides heterogénea, aumentada de tamaño. Destacan grandes soluciones de continuidad en la pared torácica anterior y la región axilar derecha, que alcanzan hasta el plano adiposo subcutáneo profundo. No se observa colecciones líquidas. Aumento de volumen y densidad de las partes blandas del flanco izquierdo. No se observan lesiones óseas destructivas.
IMPRESIÓN: Hallazgos compatibles con neumonía multifocal. Aumento de tamaño de la lesión cavitada del lóbulo superior izquierdo. Leve derrame pericárdico. Extensas soluciones de continuidad de la pared torácica, según lo descrito.